Informe de TC de tórax

Hallazgos:
Árbol tráqueo-bronquial principal permeable. No se observa focos de condensación ni nódulos de aspecto sospechoso. Superficies pleurales y pericardio sin alteraciones. Corazón de tamaño normal. Grandes vasos mediastínicos de trayecto y calibre normales. Placas ateromatosas hipodensas aórticas. Tronco de la arteria pulmonar de 24 mm de diámetro. No se observa linfonodos mediastínicos mayores de 10 mm. Esqueleto torácico sin lesiones destructivas evidentes.

Impresión diagnóstica:
Estudio sin evidencia de diseminación al tórax de primario conocido.